TC de tórax
Hallazgos: Árbol tráqueo-bronquial principal permeable. Cambios fibrocicatriciales de ambos lóbulos superiores y bronquiectasias sin variaciones respecto de estudio previo. Dos nódulos pulmonares sólidos menores de 3 mm en el segmento basal posterior izquierdo (imagen 144) y segmento posterior del lóbulo superior derecho (imagen 70), los que no presentan variaciones respecto a estudio de abril de 2014. No se observa focos de condensación. Enfisema leve sin cambios. No se observa derrame pleural. Pericardio sin alteraciones. Corazón de tamaño normal. Grandes vasos mediastínicos de trayecto y calibre normales. Ateromatosis cálcica aórtica y del tronco supraaórtico. Linfonodos mediastínicos y supraclaviculares izquierdos, discretamente aumentados de tamaño, sin cambios. Esqueleto torácico sin lesiones traumáticas ni infiltrativas evidentes.
Impresión diagnóstica: Estudio sin evidencias de diseminación intratorácica de primario conocido. Linfonodos mediastínicos y supraclaviculares izquierdos, sin cambios. Ateromatosis cálcica de aorta y tronco supraaórtico. Enfisema pulmonar leve.